Tomografía computada de tórax

Descripción de hallazgos:
Aorta torácica permeable y de calibre normal. No se observan imágenes parietales espontáneamente hiperdensas ni flap de disección. Placa ateromatosa hipodensa de superficie lisa en la aorta descendente torácica distal. El tronco de la arteria pulmonar mide 24 mm. Corazón de tamaño normal. Defecto en el septo interauricular de aproximadamente 12 mm de longitud, con paso del medio de contraste desde la aurícula izquierda hacia la derecha. No se observa derrame pericárdico. No se observa linfonodos mediastínicos aumentados de tamaño. Árbol tráqueo-bronquial principal permeable. No se observa imágenes de condensación. No se observa derrame pleural ni neumotórax.

Impresión diagnóstica:
Comunicación interauricular. Ateromatosis aórtica.